Tomografía computada de tórax
Hallazgos: Árbol tráqueo-bronquial principal permeable. Grandes vasos mediastínicos de trayecto y calibre normal. Placas calcificadas en las paredes aorticas. Nodulo de 3 mm en el segmento basal anteromedial del lobulo inferior izquierdo. No se observa derrame pleural. No se observa linfonodos mediastínicos aumentados de tamaño. Corazón de tamaño normal. Calcificaciones en arterias coronarias.
Impresión diagnóstica: Nodulo pulmonar de naturaleza indeterminada. Ateromatosis calcica aortica y coronaria.